Descripción de hallazgos:
Árbol traqueo-bronquial principal permeable. Atelectasias subsegmentarias lineales en porción declive de ambos lóbulos inferiores, a izquierda se asocia a áreas de vidrio esmerilado, posiblemente en contexto de hipoinsuflación. Parece menos probable que corresponda a contusión pulmonar. No se observan nódulos sospechosos. No se observa derrame pleural ni pericárdico. Neumotórax izquierdo leve. Corazón de tamaño normal. Grandes vasos mediastínicos de trayecto y calibre normales. No se observan linfonodos mediastínicos aumentados de tamaño. Fractura no desplazada del arco posterior de la 9ª costilla izquierda.

Impresión:
Neumotórax izquierdo . Atelectasias subsegmentarias bibasales. Fractura no desplazada de la 9ª costilla izquierda.